Tomografía computada de tórax
Descripción de hallazgos: Aorta torácica de calibre y trayecto conservados en todos sus segmentos. Ateromatosis cálcica aórtica que compromete principalmente la raíz aortica, arco aórtico y la aorta descendente. Ateromatosis cálcica de vasos supra aórticos. No se indentifican flaps de disección ni formaciones aneurismáticas. Medidas de la aorta: Segmento Medida (mm) Anillo valvular aórtico 22 Porción sinusal 34 Unión sino-tubular 28 Aorta ascendente proximal 32 Aorta ascendente distal 30 Arco aórtico transverso 25 Arco aórtico distal 25 Istmo 24 Aorta descendente 24 Aorta infradiafragmática 22 Aorta a la altura del tronco celíaco 22 Aorta a la altura de la arteria mesentérica superior 21 Aorta a la altura de las arterias renales 19 Aorta infrarrenal 18 Tronco de la arteria pulmonar de 23 mm de diámetro. Corazón de tamaño normal. Calcificaciones coronarias. Linfonodos mediastínicos de tamaño normal. Superficies pleurales y pericardio sin alteraciones. Árbol traqueo-bronquial principal permeable. Pulmones adecuadamente insuflados, sin imágenes de condensación. Nódulo calcificado de 6 mm subpleural basal izquierdo, benigno. Escaso retículo intralobulillar en el aspecto declive de ambas bases pulmonares, que puede corresponder a fenómenos de hipoinsuflación. Esqueleto torácico sin lesiones. Incidentalmente se observan quistes renales bilaterales de hasta 50 mm.
Impresión diagnóstica: Examen sin evidencia de síndrome aórtico agudo. Ateromatosis cálcica aorto-coronaria y de vasos supra aórticos.